TC de tórax

Descripción de hallazgos:
Se logra adecuado contraste a nivel de arteria pulmonar y ramas segmentarias. No se observan defectos de llene sugerentes de trombos. Arteria pulmonar a nivel de la bifurcación de calibre normal, mide 24 mm Cámaras cardiacas de tamaño normal, sin desviación de septo y con relación VD/VI menor a 1. Árbol tráqueo-bronquial principal permeable. Grandes vasos mediastínicos de trayecto y calibre normal. Pulmones bien insuflados, sin imágenes de condensación ni nódulos. Fenómenos hipoventilatorios en el aspecto posterior de ambos lóbulos inferiotes. No se observa derrame pleural. No se observa linfonodos mediastínicos aumentados de tamaño. Tiroides aumentada de tamaño con un nódulo de 9 mm en el aspecto posterior de lóbulo izquierdo.

Impresión:
Examen sin evidencia de tromboembolismo pulmonar. Bocio difuso. Nódulo tiroiodeo izquierdo.